Hallazgos:
Árbol traqueo-bronquial principal permeable. Opacidades en vidrio esmerilado de distribución periférica, que compromete todo los lóbulos pulmonares, alguna de ellas son condensante más acentuado hacia las bases. También se identifican bandas parenquimatosas subpleurales. No se identifican nódulos sospechosos mayores a 5 mm. Superficies pleurales y pericardio sin alteraciones. Corazón de tamaño normal. Calcificación de la válvula aórtica. Grandes vasos mediastínicos de trayecto y calibre normales. Placas parietales calcificadas de la aorta y ambas arterias subclavias. No se observan linfonodos mediastínicos mayores a 10 mm. Espondilosis dorsal. Esqueleto torácico sin lesiones traumáticas ni de aspecto depresivo. Disminución de la densidad hepática en forma difusa.

Impresión:
Hallazgos altamente sugerentes de neumonía por COVID-19. Ateromatosis aortocoronaria y de ambas arterias subclavias. Espondilosis dorsal. Esteatosis hepática.